Tomografía computada de tórax
Descripción de hallazgos: Leve ascenso del hemidiafragma izquierdo. Árbol traqueo-bronquial principal permeable. Bronquiolectasias aisladas en lóbulo inferior derecho sin cambios. Pulmones sin imágenes de condensación, nódulo calcificado de 3 mm en el segmento posterior del LSD (imagen 102), benigno. No han aparecido nódulos mayores de 5 mm. Superficies pleurales y pericardio sin alteraciones. Corazón de tamaño normal. Grandes vasos mediastínicos de calibre normal. Ateromatosis aórtica y coronaria. Linfonodos mediastínicos e hiliares izquierdos calcificados sin cambios. No se observa adenopatías. Espondilosis multisegmentaria. Esqueleto torácico sin lesiones traumáticas ni infiltrativas. Marcapaso bicameral con electrodos en aurícula y ventrículo derechos.
Impresión diagnóstica: Examen sin hallazgos sugerentes de diseminación torácica. Ateromatosis aorto-coronaria.